TC DE TÓRAX

HALLAZGOS:
Tráquea y bronquios principales permeables. Tubo endotraqueal con extremo distal asomado al bronquio principal derecho. Pulmones poco insuflados, con leve mayor ascenso de la cúpula diafragmática derecha. Atelectasias subsegmentarias basales asociadas a derrame pleural leve, de similar cuantía que en estudio previo. Escaso enfisema centrolobulillar. No se observan focos de condensación. No se identifica derrame pericárdico. Corazón de tamaño normal. Grandes vasos mediastínicos permeables de calibre conservado. Ateromatosis aorto coronaria. Linfonodos calcificados paratraqueales hiliares derechos. Sonda enteral avanzada hacia el abdomen. Persisten escasas burbujas mediastínicas retroesternales. Colección líquida adyacente a la anastomosis, de menor cuantía que en estudio previo, actualmente filiforme. No se observan burbujas adyacentes. Extremos distales de ambos drenajes de similar de localización en estudio previo, adyacente a la anastomosis. Enfisema de partes blandas, sin cambios significativos. No se identifican lesiones óseas traumáticas ni destructivas.

IMPRESIÓN:
Intubación monobronquial derecha. Disminución del tamaño de la colección perianastomótica. Disminución del neumomediastino. Derrame pleural bilateral leve asociado a atelectasias subsegmentarias, sin cambios.